TC DE TÓRAX

ANTECEDENTES:
Estudio preoperatorio, cardiopatía coronaria.

HALLAZGOS:
Artefacto por movimiento respiratorio y adquisición en espiración, que disminuye la calidad de imagen. Vía aérea principal permeable. No se observa focos de condensación ni nódulos pulmonares de carácter sospechoso. Pequeño nódulo calcificado basal izquierdo, benigno. No se observa derrame pleural. Grandes vasos mediastínicos de calibre conservado. Placas de ateroma calcificadas en la raíz aórtica, en el arco y aorta descendente. No se observa placas significativas en la aorta ascendente tubular. Troncos supraaórticos elongados. Corazón de tamaño conservado. Extensas calcificaciones en arterias coronarias. No se observa derrame pericárdico. No se identifica adenopatías. Pequeña hernia hiatal por deslizamiento. La distancia mínima entre la tabla interna del esternón y el corazón es de 9 mm, medido a nivel del cuerpo distal. No se observa lesiones óseas infiltrativas.

IMPRESIÓN:
Ateromatosis aortocoronaria. Hernia hiatal.